TC de tórax

Hallazgos:
Tráquea de calibre conservado y permeable. Aorta, tronco de la arteria pulmonar y vasos supraaórticos de calibre conservado. Vía venosa yugular derecha con su extremo distal en vena cava superior. Corazón de tamaño normal. No se observa derrame pericárdico. No se observa adenopatías mediastínicas. Foco de relleno alveolar en el segmento apical y posterior del lóbulo superior derecho con presencia de dos cavitaciones, la mayor de ellas de 28 mm de diámetro mayor. Condensación atelectásica del lóbulo inferior derecho, asociada a derrame pleural gran cuantía, con signos de loculación en el tercio superior. Condensación atelectásica del lóbulo inferior izquierdo. Severo derrame pleural derecho. Engrosamiento y depósitos radiodensos en las superficies pleurales a izquierda (antecedente de pleurodesis). Leve neumotórax derecho.

Impresión:
Condensación atelectásica en el lóbulo superior e inferior derecho con cavitaciones. Condensación atelectásica del lóbulo inferior izquierdo. Derrame pleural derecho loculado. Leve neumotórax derecho.